Informe de TC de tórax
Hallazgos: Vía aérea principal permeable. No se observan imágenes de condensación. Nódulo paracisural del lóbulo medio y otro en el segmento apical del LSD, ambos sin cambios respecto a control previo. Atelectasia subsegmentaria segmento anterior lóbulo superior izquierdo. No se observa derrame pleural. Arteria vertebral izquierda nace del arco aórtico como una variante anatómica, ya descrito en examen previo. Grandes vasos mediastínicos de trayecto y calibre conservados. Corazón de tamaño conservado. Pericardio sin alteraciones. No se observan linfonodos mediastínicos mayores de 10 mm. Esqueleto torácico sin lesiones traumáticas ni infiltrativas evidentes.
Impresión: Pequeños nódulos pulmonares derechos estables.